INFORME DE TC DE TÓRAX
HALLAZGOS: Tráquea y bronquios principales permeables. Persisten tenues opacidades centrolobulillares agrupadas en vidrio esmerilado en el segmento basal posterior del LII, sin cambios. Pequeño nódulo sólido de comportamiento benigno, de 3 mm en el segmento apical del LSD (imagen 52). No han aparecido otros nódulos pulmonares. No se identifican focos de condensación. Corazón de tamaño normal. No se observa derrame pericárdico. Grandes vasos mediastínicos de calibre y trayecto normales. Leve ateromatosis cálcica del arco aórtico. No se identifican linfonodos hiliares ni mediastínicos aumentados de tamaño. No se observan lesiones óseas de aspecto agresivo. Reservorio de quimioterapia en región pectoral izquierda, con el extremo distal del catéter en la vena cava superior.
IMPRESIÓN DIAGNÓSTICA: Tenues densidades en vidrio esmerilado en el lóbulo inferior izquierdo, sin cambios. Leve ateromatosis aórtica.